INFORME DE TC DE TÓRAX
HALLAZGOS: Árbol tráqueo-bronquial principal permeable. Grandes vasos mediastínicos de calibre y trayecto conservado, con algunas calcificaciones a nivel del arco aórtico. Múltiples focos de condensación con broncograma aereo , los mas extensos en el segmento apical y posterior del LSD y apico posterior y superior del LSI y otros focos menores en el segmento basal posterior derecho y basal anteromedial izquierdo. La mayoría de estas condensaciones tienen vidrio esmerilado periférico. Los focos de condensación se asocian opacidades nódulares bilaterales, algunos de ellos en vidrio esmerilado, los mayores en el segmento basales anterior derecho y basal superior izquierdo, de 7 mm. Aprox. y nódulos de contornos bien definidos. Leve derrame pleural bilateral. No se observa neumotórax. Adenopatias hiliares, paratraqueales derechas anteriores y mediastinicas anteriores de hasta 15 mm de diámetro Corazón de tamaño normal. Via venosa central , con su extremo insinuado en aurícula derecha.
IMPRESIÓN DIAGNÓSTICA: Multiples focos de condensacion, de predomio en apices pulmonares, asociados a nodulos pulmonares bilaterales, hallazgos compatibles con neumonia. En el diagnóstico diferencial considerar una aspergilosis pulmonar angioinvasiva. Leve derrame pleural bilateral. Adenopatías mediastínicas e hiliares.